TC de tórax

Hallazgos:
Árbol tráqueo-bronquial principal permeable. Ha desaparecido el foco de condensación del lóbulo medio y el derrame pleural bilateral. No han aparecido nuevos focos de condensación ni nódulos de aspecto sospechoso. Finas bandas atelectásicas bibasales. Superficies pleurales y pericardio sin alteraciones. Corazón de tamaño normal. Grandes vasos mediastínicos de trayecto y calibre normales. Tronco de la arteria pulmonar de 25 mm de diámetro. Dilatación de rama arterial pulmonar para el segmento basal posterior del lóbulo inferior derecho, con contenido hipodenso central, compatible con trombo. No se observa linfonodos mediastínicos aumentados de tamaño. Glándula tiroides levemente aumentada de tamaño a expensas de pequeños nódulos bilaterales. Algunos focos escleróticos en cuerpos vertebrales dorsales, inespecíficos y sin cambios. Catéter venoso central yugular derecho con extremo distal en aurícula derecha y catéter reservorio de quimioterapia pectoral izquierdo con extremo distal en vena cava superior.

Impresión:
Tromboembolismo pulmonar de aspecto agudo segmentario basal derecho, sin signos de sobrecarga ventricular derecha. Resolución del foco de condensación derecho y del derrame pleural bilateral. Nódulos tiroideos.